INFORME DE TC DE TÓRAX

HALLAZGOS:
Tráquea y bronquios permeables, de calibre normal. Pulmones adecuadamente insuflados, presentan mínimo enfisema paraseptal en los lóbulos superiores y finas opacidades reticulares basales posteriores que se revierten al adquirir en prono. No se demostró nódulos pulmonares sospechosos. Corazón y grandes vasos del mediastino de trayecto normal. No se demostró adenopatías mediastínicas. Aorta torácica elongada, de calibre normal. No se demostró lesiones óseas destructivas.

IMPRESIÓN:
: Estudio sin evidencias de diseminación torácica. Leve enfisema.